Informe de TC de tórax
Hallazgos: Vía aérea central permeable. Enfisema pulmonar leve de distribución preferente centrolobulillar, homogénea. No se demostró nódulos pulmonares sospechosos. Las superficies pleurales, y el pericardio no muestran alteraciones. El corazón y grandes vasos mediastino son de calibre, y trayecto normales, no hay linfoadenopatías mediastínicas.
Impresión: Sin evidencia de diseminación torácica. Enfisema leve.